Tomografía computada de tórax
Hallazgos: Examen limitado por artefacto de movimiento y respiración del paciente. Árbol traqueo-bronquial principal permeable, con material de sutura y amputación del bronquio al lóbulo medio. Signos de lobectomía del lóbulo medio, asociado a disminución de volumen del pulmón derecho con material de sutura a nivel de la cisura menor, sin cambios. Finas bandas cicatriciales de predominio basal y cambios postquirúrgicos de los arcos costales posteriores de los arcos posteriores de la 4ta a 6ta costillas derechas. Algunas áreas de enfisema centrolobulillar y paraseptal. No se observa focos de condensación. Tampoco se identifican nódulos pulmonares de aspecto sospechoso. Corazón de tamaño normal. Marcapasos pectoral derecho con electrodos cuyos extremos distales están en aurícula y ventrículo derechos. Grandes vasos mediastínicos de trayecto y calibre normales. Placas de ateroma calcificadas en arco aórtico y en coronarias. No se observan linfonodos hiliares ni mediastínicos aumentados de tamaño. Esqueleto torácico sin lesiones infiltrativas evidentes. Nódulos tiroídeos bilaterales, sin cambios.
Impresión diagnóstica: Cambios postquirúrgicos de una lobectomía derecha, con resección de arcos costales posteriores de la 4ta a 6ta costilla derecha, sin cambios. Enfisema centrolobulillar y paraseptal. Ateromatosis calcificada aórtica y coronaria. Nódulos tiroideos bilaterales, sin cambios.